INFORME DE TC DE TÓRAX
DESCRIPCIÓN DE HALLAZGOS: En el territorio vascular pulmonar no se observan defectos de llene que sugieran tromboembolismo. Tronco de la arteria pulmonar de calibre normal. La relación ventrículo derecho-ventrículo izquierdo es menor de 1. Moderado derrame pleural bilateral, asociado a condensación atelectásica de ambos lóbulos inferiores. El resto del parénquima pulmonar no se observan alteraciones. No se observan linfonodos hiliares o mediastínicos aumentados de tamaño.
IMPRESIÓN: Examen negativo para tromboembolismo pulmonar. Derrame pleural bilateral, asociado a condensación atelectásica.